TC de tórax
Hallazgos: Árbol tráqueo-bronquial principal permeable. Grandes vasos mediastínicos de trayecto y calibre normal. Ateromatosis cálcica del arco aórtico, aorta descendente y troncos supraaórticos. Pulmones regularmente insuflados, con imágenes reticulares de predominio en las bases y hacia posterior, pudiese estar en el contexto de fenómenos hipoventilatorios. Bandas atelectásicas bibasales. No se observa derrame pleural. No se observa linfonodos mediastínicos aumentados de tamaño. Cardiomegalia En cortes abdominales se observa imagen hipodensa renal derecha de 23 mm.
Impresión: Ateromatosis cálcica aórtica. Imagen renal derecha de aspecto quistico.